Tomografía computada de tórax
Hallazgos: Vía aérea principal permeable. Engrosamiento de las paredes bronquiales centrales. Secreciones en el lumen de la tráquea y bronquio fuente derecho. Aumento del diámetro anteroposterior de la tráquea. No se observa focos de condensación. Opacidad en banda pleuropulmonar apical derecha, con calcificación gruesa, posiblemente secuelar. Foco de vidrio esmerilado subpleural de aproximadamente 23 mm en el segmento anterior del lóbulo superior izquierdo. Leve enfisema paraseptal. Leve derrame pleural bilateral, mayor a derecha, con densidad de agua. Atelectasia parcial posterior de los lóbulos inferiores. Grandes vasos mediastínicos permeables y de calibre normal. Placas de ateroma parcialmente calcificadas parietales aórticas y en troncos supraaórticos, varias hipodensas de superficie irregular en la aorta descendente. Catéter yugular derecho con extremo en vena cava superior. Corazón de tamaño normal, sin derrame pericárdico. Glándula tiroides aumentada de tamaño, con pequeños nódulos hipodensos bilaterales. Linfonodos paratraqueal inferior derecho y subcarinal aumentados de tamaño hasta 12 mm. No se observa lesiones óseas de carácter destructivo.
Impresión diagnóstica: Derrame pleural bilateral mayor a derecha. Opacidad focal en vidrio esmerilado en el lóbulo superior izquierdo, que puede ser de origen inflamatorio. Adenopatías mediastínicas. Leve enfisema pulmonar. Ateromatosis aórtica y de troncos supraaórticos. Bocio nodular.